TOMOGRAFÍA COMPUTADA DE TÓRAX
DESCRIPCIÓN DE HALLAZGOS: Tráquea y bronquios fuentes permeables. Extenso derrame pleural derecho y moderado izquierdo, con densidad de agua y sin signos de loculación. Atelectasia completa del lóbulo inferior derecho y de gran parte del lóbulo medio y lóbulo inferior izquierdo. No se observa neumotórax. Grandes vasos mediastínicos permeables y de calibre conservado. Calcificaciones parietales aórticas. Corazón de tamaño normal. Leve derrame pericárdico. No se observaron adenopatías. Sin lesiones óseas de carácter infiltrativo. Secuelas de fracturas costales anteriores derechas. Calcificaciones en las partes blandas adyacentes a las articulaciones glenohumerales.
IMPRESIÓN DIAGNÓSTICA: Derrame pleural bilateral extenso, mayor a derecha. Atelectasias bilaterales. Leve derrame pericárdico.